Tomografía computada de tórax

Hallazgos:
Árbol traqueo-bronquial principal permeable. No se observan focos de condensación ni nódulos sospechosos. Trazas de enfisema centrolobulillar. Granuloma calcificado de 2 mm en el segmento postero basal derecho. Atelectasia subsegmentaria posterior del lóbulo superior derecho, acompañado de bronquiectasias y bronquiolectasias. Superficie pleural y pericárdica sin alteraciones. Corazón de tamaño normal. Grandes vasos mediastínicos de calibre conservado. Ateromatosis cálcica aórtica. No se observan linfonodos mediastínicos mayores de 10 mm. En los arcos costales anteriores derechos desde la cuarta a la octava se observan focos escleróticos con aspecto de fracturas con hallazgos de consolidación en evolución Foco de esclerosis cortical en el aspecto posterior de la quinta costilla derecha. Cambio degenerativo dorsolumbares.

Impresión:
Fracturas costales derechas con signos de consolidación en evolución. Pequeño foco de esclerosis cortical en la quinta costilla derecha, benigna.